Tomografía computada de tórax
Descripción de hallazgos: Adecuada opacificación de la arteria pulmonar, sus ramas principales y sus principales ramas segmentarias. No se observan defectos de lleno que sugieran trombos. Tronco pulmonar de calibre normal. Relación VD / VI menor de 1. Restantes grandes vasos del mediastino de calibre conservado, permeables. Ateromatosis aórtica. No se observan adenopatías mediastínicas. No hay signos de derrame pleural ni pericárdico. Vía aérea principal permeable. Parénquima pulmonar sin focos de condensación ni nódulos de aspecto sospechoso. Esqueleto torácico sin lesiones infiltrativas. Cálculos calcificados en la vesícula de hasta 18 mm. Lesión focal hepática derecha calcificada de 19 mm.
Impresión: Examen sin evidencias de tromboembolismo pulmonar. Ateromatosis aórtica. Colelitiasis.